Informe de TC de tórax
Hallazgos: Vía aérea principal permeable. En este control las extensas opacidades en vidrio esmerilado muestran mayor densidad y extensión, lo cual es más evidente en lóbulos superiores donde tienden a condensar, conservando similar distribución. También se aprecia mayor engrosamiento septal. Hacia el aspecto posterior y basal de lóbulos inferiores predominan las imágenes de condensación. No se identifica derrame pleural significativo. Aorta torácica con leve dilatación del segmento ascendente y placas calcificadas en región sinusal, en arco y aorta descendente. Corazón de tamaño normal, con calcificaciones coronarias. Pericardio fino, sin derrame. Resto del estudio sin cambios.
Impresión: Control de neumonía COVID 19, con progresión de las opacidades pulmonares bilaterales en densidad y extensión. Resto de estudio sin nuevos hallazgos.